TC de tórax

Hallazgos:
Vía aérea principal permeable. No se observa focos de condensación ni nódulos pulmonares de carácter sospechoso. No se identifica derrame pleural ni neumotórax. Pequeña opacidad atelectásica basal derecha. Grandes vasos del mediastino permeables y de calibre conservado. Defecto de llene hipodenso y dilatación de rama de la arteria pulmonar para el segmento basal posterior del lóbulo inferior derecho compatible con trombo y otro defecto central similar en el lumen de la vena yugular interna derecha. Corazón de tamaño normal, no se observa derrame pericárdico. No se observa adenopatías mediastínicas, hiliares ni axilares. Fractura desplazada de la apófisis transversa derecha de L1 y pequeña fractura no desplazada de la apófisis transversa izquierda de la misma vértebra. No se observa otras lesiones óseas traumáticas ni destructivas.

Impresión:
Tromboembolismo pulmonar segmentario basal derecho de aspecto agudo, sin signos de sobrecarga ventricular derecha. Pequeño trombo de aspecto reciente en vena yugular interna derecha. Fracturas de apófisis transversas de L1.